TC de tórax
Descripción de hallazgos: Tráquea y bronquios principales permeables, de calibre normal. Pulmones adecuadamente insuflados. Engrosamiento pleuro parenquimatoso en segmentos posterior y apical del lóbulo superior derecho con calcificaciones de aspecto secuelar. Sin condensación, nódulos, derrame pleural ni neumotórax. No se observa linfonodos mediastínicos mayores de 10 mm. Corazón de tamaño normal. Sin derrame pericárdico. Grandes vasos mediastínicos de trayecto y calibre normal. Ateromatosis aortica. Esqueleto torácico sin lesiones infiltrativas ni traumáticas evidentes.
Impresión diagnóstica: Engrosamiento cicatricial pleuro parenquimatoso en lóbulo superior derecho. Ateromatosis aórtica.